TC de tórax
Descripción de hallazgos: Examen técnicamente adecuado, con buena opacificación de la arteria pulmonar y sus ramas. No se observan defectos de llene en el árbol arterial pulmonar compatibles con trombos. Tronco de la arteria pulmonar de 27 mm de diámetro. Cardiomegalia y dilatación de ambas auriculas, mayor a derecha, con restantes cámaras cardiacas de tamaño conservado, con relación VD/VI < 1. Grandes vasos mediastínicos sin alteraciones. Ateromatosis calcificada aortica y coronaria. Linfonodos hiliares derecha, algunos calcificados, sin otros linfonodos mediastínicos aumentados de tamaño. Superficies pleurales y pericardio sin alteraciones. Árbol traqueo-bronquial principal permeable. Campos pulmonares sin imágenes de condensación ni nódulos mayores a 5 mm. Imagen cicatricial apical dercha y enfisema centro lobulillar de predominio en LM y LID. Hernia hiatal por deslizamiento. Esqueleto torácico sin lesiones traumáticas ni infiltrativas evidentes.
Impresión diagnóstica: Examen sin evidencias de tromboembolismo pulmonar ni sindrome aortico agudo. Cardiomegalia y dilatación de ambas auriculas, mayor a derecha. Ateromatosis calcificada aorto coronaria. Enfisema pulmonar. Hernia hiatal por deslizamiento.